Tomografía computada de tórax
Antecedentes clínicos: sospecha de filtración de yeyuno - yeyuno anastomosis.
Hallazgos: Artefacto por movimiento respiratorio. Tráquea y bronquios permeables. Nódulo hipodenso en el aspecto inferior de la carina de 5 mm insinuado en bronquio fuente izquierdo, posiblemente secreciones. Ascenso del hemidiafragma izquierdo. Enfisema pulmonar centrolobulillar moderado y paraseptal leve. Leve derrame pleural bilateral, mayor a izquierda. Atelectasia de segmentos basales posteriores de los lóbulos inferiores. No se identifica áreas de condensación ni lesiones nodulares pulmonares. Corazón de tamaño normal. Escaso derrame pericárdico. Arteria pulmonar de calibre conservado. Aorta de calibre normal, con placas de ateroma calcificadas en las paredes. . No se identifica adenopatías en mediastino. Sonda enteral avanzada a abdomen. No se observa filtración del medio de contraste enteral en el tórax. Lesiones hipodensas en 4to y 6to arcos costales anteriores derechos, que destruyen la cortical interna. Pequeño foco esclerótico en el 3er arco costal derecho.
Impresión: Leve derrame pleural bilateral, mayor a izquierda. Moderado enfisema pulmonar. Escaso derrame pericárdico. Ateromatosis y elongación aórtica. Lesiones osteolíticas costales derechas, de naturaleza indeterminada.